Tomografía computada de tórax
Antecedentes clínicos: Cáncer de recto operado 2013, control y seguimiento anual. Se compara con examen de noviembre de 2016.
Descripción de hallazgos: Vía aérea principal permeable. No se observa focos de condensación ni nódulos pulmonares. No se identifica derrame pleural. Grandes vasos mediastínicos permeables y de calibre conservado, con placas de ateroma calcificadas parietales aórticas y de troncos supraaórticos. Corazón de tamaño normal con calcificaciones en arterias coronarias. No se observa derrame pericárdico. No se observa adenopatías. Nódulo con densidad de tejido adiposo en el músculo subescapular derecho, de 22 mm de diámetro en el plano axial. No se observa lesiones óseas activas. Pequeño nódulo hipodenso tiroideo izquierdo.
Impresión diagnóstica: Sin evidencias de diseminación secundaria. Ateromatosis aortocoronaria. Nódulo de estirpe lipomatosa muscular subescapular derecho, posiblemente lipoma. Pequeño nódulo tiroideo izquierdo.